Tomografía computada de tórax
Descripción de hallazgos: Árbol tráqueo-bronquial principal permeable. Aumento de grosor de las paredes bronquiales. Grandes vasos mediastínicos de trayecto y calibre normal. Pulmones sin imágenes de condensación ni nódulos. Bandas atelectásicas bibasales. Leve enfisema paraseptal y centrolobulillar a izquierda. No se observa derrame pleural. No se observan linfonodos mediastínicos aumentados de tamaño. Corazón de tamaño normal. En cortes abdominales se observa quiste de 9mm en lóbulo hepático izquierdo
Impresión: Enfisema leve a izquierda. Quiste hepático.